Informe de TC de tórax
Descripción de hallazgos: Árbol tráqueo-bronquial principal permeable. Grandes vasos mediastínicos de trayecto y calibre normal. Pulmones bien insuflados, sin sombras de condensación. Pequeños nódulos calcificados menores a 2 mm en el segmento anterior basal del lobulo inferior derecho y segmento apicoposterior del lobulo superior izquierdo, presentes en examen previo. No se observa derrame pleural ni neumotórax. Las adenopatías retrocrurales y periaórticas presentes en examen previo se observan disminuidas de tamaño, la mayor de ellas mide actualmente 13mm (previamente 16mm). Corazón de tamaño normal.
Impresión: Adenopatías retrocrurales y periaórticas, de menor tamaño respecto a examen previo. Nódulos pulmonares de aspecto benigno, sin cambios respecto a examen previo.